Descripción de hallazgos: Tráquea y bronquios principales permeables. Se observan opacidades nodulares de relleno alveolar bilaterales marginadas por opacidad en vidrio esmerilado (halo), la mayor localizada en segmento basal lateral del lóbulo inferior derecho, mide 11 mm. No se observa derrame pleural. No se observan linfonodos mediastínicos aumentados de tamaño. Corazón de tamaño normal, con marcada disminución de densidad del pool sanguineo en las cámaras cardíacas, lo que traduce anemia severa. Mínima cantidad de líquido pericárdico. Grandes vasos mediastínicos de trayecto y calibre conservado. Esqueleto sin lesiones destructivas.
Impresión diagnóstica: Múltiples nódulos pulmonares con halo en vidrio esmerilado, sugerente de infección fúngica angioinvasiva. Mínimo derrame pericárdico. Signos de anemia severa.